TC de tórax
Hallazgos: Árbol traqueo-bronquial principal permeable. Pulmones adecuadamente insuflados, sin imágenes de condensación Opacidad focal mixta de 5 mm (imagen 67) en el segmento basal medial del LID. Presenta una densidad lineal en el centro de aproximadamente 5 mm. Adyacente a el se observa un osteofito vertebral prominente. Superficies pleurales y pericardio sin alteraciones. Corazón de tamaño normal. Grandes vasos mediastínicos de trayecto normales. . Placas calcificadas aorticas y de vasos supraaórticos No se observan linfonodos mediastínicos aumentados de tamaño. Esqueleto torácico sin lesiones traumáticas ni infiltrativas evidentes.
Impresión: Opacidad focal mixta del LID ¿fibrosis periosteofito?. Ateromatosis aortica y de vasos supraaórticos.